Tomografía computada de tórax
Hallazgos: Examen técnicamente adecuado, con buena opacificación de la arteria pulmonar y sus ramas. No se observan defectos de llene en el árbol arterial pulmonar compatibles con trombos. Tronco de la arteria pulmonar de 29 mm de diámetro. Cámaras cardiacas aumentadas de tamaño, con relación VD/VI < 1. Grandes vasos mediastínicos de calibre normal. Ateromatosis aórtica y coronaria. No se observan linfonodos mediastínicos aumentados de tamaño. Pericardio sin alteraciones. Árbol traqueo-bronquial principal permeable. Pulmones adecuadamente insuflados, sin imágenes de condensación ni nódulos sospechosos. Leve derrame pleural bilateral con densidad de agua, sin signos de loculación. Atelectasias pasivas del parenquima pulmonar subyacente Fractura por aplastamiento de T8,T12 y L1.
Impresión diagnóstica: Examen sin evidencias de tromboembolismo pulmonar. Leve derrame pleural bilateral. Ateromatosis aórtica.